TOMOGRAFÍA COMPUTADA DE TÓRAX

ANTECEDENTES CLÍNICOS:
Se compara con tomografía de julio de 2019.

HALLAZGOS:
Vía aérea principal permeable. No se observa focos de condensación ni nódulos pulmonares. Tampoco derrame pleural. Grandes vasos mediastínicos permeables y de calibre normal. Pequeños nódulos tiroideos bilaterales. Reservorio de quimioterapia subcutáneo torácico anterior derecho, con extremo de catéter en vena cava superior. Corazón de tamaño normal, no se observa derrame pericárdico. No se identificaron adenopatías. Muy pequeña hernia hiatal por deslizamiento. Sin lesiones óseas de carácter agresivo.

IMPRESIÓN:
Sin evidencia diseminación torácica. Pequeños nódulos tiroideos. Pequeña hernia hiatal.